TC de tórax
Hallazgos: Vía aérea principal permeable. No se observa focos de condensación. Se ha hecho evidente dos nódulos pulmonares en el lóbulo inferior derecho de 4 y 2 mm (imagen 98). ha aumentado de tamaño un nódulo de 2 mm a 4 mm en la periferia del segmento basal anterior del lóbulo inferior derecho (imagen 120) y ha aparecido un pequeño nódulo de 2 mm en el segmento basal anteromedial del lóbulo inferior izquierdo (imagen 100). Los restantes pequeños nódulos menores de 4 mm persisten sin variaciones. Atelectasia subsegmentaria la língula. No se observa derrame pleural. Grandes vasos mediastínicos permeables. Catéter central izquierdo con extremo distal en vena cava superior. Corazón de tamaño normal. Linfonodos mediastínicos menores de 10 mm. Persiste linfonodo retrocrural derecho de 100 mm, sin cambios significativos. Esqueleto torácico sin lesiones destructivas.
Impresión: Nódulos pulmonares bilaterales, tres de ellos de reciente aparición y uno de leve mayor tamaño que en examen previo. Resto sin cambios.